Descripción de hallazgos:
Vía aérea principal permeable. Persisten sin cambios significativos las extensas áreas de panalización pulmonar bilateral subpleural asimétrico, con mayor compromiso del campo pulmonar derecho y de predominio basal. Al comparar con estudio previo se aprecia leve diminución de las opacidades en vidrio esmerilado en el lóbulo superior derecho y resolución prácticamente completa de los focos en vidrio esmerilado que comprometían la língula. Persisten sin cambios las imágenes nodulares intraquísticas bilaterales en ambos lóbulos inferiores y de mayor cuantía a derecha, sugerentes de micetoma. No se observa nódulos pulmonares de carácter sospechoso. No se identifica derrame pleural ni pericárdico significativo. Aorta torácica ascendente de calibre límite normal alto, mide hasta 40 mm. Placas ateromatosas calcificadas en aorta y troncos vasculares supraaórticos. Dilatación del tronco de la arteria pulmonar, mide 30 mm. Calcificaciones en vasos coronarios, en anillo mitral y en el plano valvular aórtico. Linfonodos mediastínicos levemente aumentados de tamaño hasta 10 mm. Corazón de tamaño normal. Gran hernia hiatal con ascenso de fondo y parte del cuerpo gástrico. Fractura por aplastamiento de cuerpo vertebral de T8, sin cambios. No se observan lesiones óseas de aspecto agresivo.

Impresión:
Enfermedad pulmonar difusa fibrosante compatible con UIP, con imágenes en los lóbulos inferiores compatibles con micetomas, sin cambios significativos. Ha disminuido el compromiso en vidrio esmerilado del lóbulo superior derecho y se han resuelto las opacidades focales de la língula. Resto sin cambios.